Descripción de hallazgos:
Árbol tráqueo-bronquial principal permeable. Tenue engrosamiento nodular de la pared traqueal posterolateral izquierda de 1.5 mm, levemente por sobre la orquilla esternal. Arquitectura pulmonar conservada. No se observa imágenes de condensación. Nódulo de 2 mm en el LSI (im 71) Superficies pleurales y pericardio sin alteraciones. Grandes vasos mediastínicos de trayecto y calibre normal. La arteria vertebral izquierda nace directamente del cayado aórtico, como variante anatómica. Placas de ateroma no calcificadas en aorta torácica. Corazón de tamaño normal. Calcificaciones en el plano valvular aortico y de arterias coronarias. No se observa derrame pleural. Linfonodos paracardíacos derechos de hasta 6 mm de diámetro mayor. Esqueleto torácico sin lesiones destructivas.

Impresión diagnóstica:
Pequeño nódulo izquierdo de naturaleza indeterminada. Ateromatosis aorto-coronaria. Adenopatías paracardíacas.